Informe de TC de tórax
Hallazgos: Tráquea y bronquios principales permeables. Pequeño traqueocele postero lateral izquierdo, sin cambios. No se observan focos de condensación. Pequeños focos de aumento atenuación en vidrio esmerilado en el pulmón izquierdo, más evidente en el lóbulo inferior. Numerosos nódulos sólidos bilaterales de hasta 7 mm pericisurales y subpleurales, de similar tamaño que en estudio previo. El nódulo más grande mide 7 mm y se localiza en el segmento basal posterior del lóbulo inferior izquierdo (imagen 235). No se observa derrame pleural ni pericárdico. Corazón de tamaño conservado. Grandes vasos mediastínicos de calibre conservado. Placas de ateromatosis calcificada aórticas. Linfonodos mediastínicos, hiliares, axilares de tamaño conservado. No se observan lesiones óseas traumáticas ni infiltrativas.
Impresión: Nódulos pulmonares bilaterales estables. Focos de vidrio esmerilado en el pulmón izquierdo, de aspecto inflamatorio inespecíficas. Se sugiere considerar un covid19 entre las posibilidades diagnósticas.